Tomografía computada de tórax
Hallazgos: Vía aérea principal permeable. Algunas dilataciones bronquiales cilíndricas en los lóbulos inferiores. No se observa focos de condensación ni nódulos pulmonares de carácter sospechoso. Bandas atelectásicas bilaterales. No se observa derrame pleural ni nódulos en la superficie pleural. Glándula tiroides aumentada de tamaño, heterogénea. Grandes vasos mediastínicos permeables y de calibre conservado. Corazón de tamaño normal. Calcificaciones coronarias. No se observa derrame pericárdico. No se identifica adenopatías. Pequeña hernia hiatal por deslizamiento. Calcificación grosera en región mamaria derecha. No se observa lesiones óseas traumáticas o destructivas.
Impresión: Bocio. Ateromatosis coronaria. Hernia hiatal.